Tomografía computada de tórax
Hallazgos: Examen realizado con énfasis de estudio de arteria pulmonar. Se obtuvo buena representación del tronco y las ramas de la arteria pulmonar. No se observan defectos de llenado sugerentes de trombos. Calibre del tronco de la arteria pulmonar alcanza 2,3 cm. La relación entre el diámetro del ventrículo derecho y el ventrículo izquierdo es menor a 1. No se observa derrame pericárdico ni derrame pleural. En parénquima pulmonar no observo focos de condensación. Múltiples placas ateromatosas calcicas en aorta torácica. Pequeño nodulo pulmonar en base pulmonar izquierda, mide 4 mm, calcificado, con aspecto benigno
Impresión: Examen sin evidencias de tromboembolismo pulmonar. Ateromatosis calcica de aorta toracica.